Informe de TC de tórax
Hallazgos: Examen técnicamente adecuado, con buena opacificación de la arteria pulmonar y sus ramas. Defecto de llene parcial que se extiende desde el tronco de la arteria pulmonar hacía las arterias pulmonares derecha e izquierda, asociado a defectos de casi completos en el tronco anterior y en la bifurcación de la rama interlobar a derecha y en los troncos anterior e inferior a izquierda, todos compatibles con trombos. Tronco de la arteria pulmonar de 25 mm de diámetro. Cámaras cardíacas de tamaño conservado, con relación VD / VI menor a 1. Ateromatosis cálcica y no cálcica en el arco aórtico y la aorta descendente, con algunas de aspecto irregular en su segmento más distal. No se observan linfonodos mediastínicos aumentados de tamaño. Adenopatías axilares derechas de hasta 13 mm. Superficies pleurales y pericardio sin alteraciones. No se observa derrame pleural. Árbol traqueo-bronquial principal permeable. Parénquima pulmonar con tenue vidrio esmerilado difuso bilateral, probablemente por hipo ventilación. No se observan nódulos pulmonares mayores de 5 mm, en particular no se identifican áreas de condensación ni áreas que sugieran infarto pulmonar. Lesión quística ovalada de 19 x 31 mm en el mediastino posterior a nivel del cayado de la vena ácigos, con una fina calcificación periférica, sin presentar realce con el medio de contraste, de similares características que en el estudio previo. Estructuras óseas sin lesiones destructivas o infiltrativas.
Impresión: Trombo embolismo pulmonar agudo multisegmentario bilateral, sin signos de sobrecarga ventricular derecha. Lesión quística del mediastino posterior, de aspecto no agresivo, sin cambios respecto a estudio previo. Adenopatías axilares derechas, de naturaleza indeterminada. Ateromatosis aórtica.